Informe de TC de tórax

Hallazgos:
Traquea y bronquios principales permeables. Focos de condensación en lóbulo superior izquierdo asociado a múltiples focos en vidrio esmerilado ubicados en segmentos apical y posterior del lóbulo superior derecho, segmento medial del lóbulo medio, língula y segmentos basales del lóbulo inferior izquierdo. Derrame pleural bilateral de carácter leve, mayor a izquierda. Corazón aumentado de tamaño. No hay derrame pericardico. Aorta de calibre conservado. Adenopatías mediastínicas de hasta 16 mm de diámetro. Vía venosa central con su extremo distal en aurícula derecha. Sonda enteral con su extremo distal en antro gástrico.

Impresión:
Hallazgos compatibles con neumonia multifocal bilateral asociada a derrame pleural bilateral de carácter leve y adenopatías mediastínicas. Cardiomegalia.